INFORME DE TC DE TÓRAX
HALLAZGOS: Focos de panal, retículo y bronquiectasias por tracción de predominio basal, periférico y heterogéneo, de similar extensión que en estudio previo. No se identifica focos de condensación ni nódulos sospechosos. Leve enfisema pulmonar paraseptal. Vía aérea principal permeable, con engrosamiento parietal difuso. Superficies pleurales y pericardio sin alteraciones. Grandes vasos mediastínicos de calibre normal. Aorta elongada con calcificaciones parietales del arco aórtico y aorta descendente y de vasos supraaórticos. Corazón de tamaño normal. Calcificaciones en arterias coronarias. Adenopatías mediastínicas sin cambios significativos de tamaño, el mayor paratraqueal derecho mide 11 mm. Esqueleto torácico sin lesiones destructivas. Secuela de fractura costales. Hernia hiatal por deslizamiento. Nódulo renales hipodensos de aspecto quístico visibles sin cambios significativos.
IMPRESIÓN DIAGNÓSTICA: Enfermedad pulmonar intersticial difusa fibrosa, con patrón compatible con UIP, sin evidencias de progresión. Leve enfisema pulmonar. Adenopatías mediastínicas, estables. Ateromatosis aortocoronaria. Hernia hiatal.